Tomografía computada de tórax

Descripción de hallazgos:
Árbol traqueobronquial principal permeable. No se observan focos de condensación ni nódulos pulmonares de aspecto sospechoso. Cicatriz retráctil pleuroparenquimatosa en el vértice izquierdo. Grandes vasos mediastínicos de calibre normal. Ateromatosis parcialmente calcificada de la pared aórtica. Como variante anatómica la AC común izquierda de origen conjunto con tronco braquiocefálico derecho. Corazón de tamaño normal, sin derrame pericárdico. No se observa linfonodos mediastínicos que midan mas 10 mm. Pequeño linfonodo en la cadena mamaria interna derecha de 3 mm, inespecífico. Nódulos tiroideo hipodensos de hasta 8 mm. Pequeñas calcificaciones en el tejido mamario bilateral. Sin lesiones óseas de aspecto agresivo. Reservorio de quimioterapia en hemitórax derecho con catéter venoso central yugular derecho con su extremo distal en unión cavo atrial.

Impresión diagnóstica:
Sin evidencia de diseminación torácica de primario conocido. Ateromatosis aórtica. Nódulos tiroideos.